Informe de TC de tórax
Hallazgos: Tráquea y bronquio izquierdo permeable, el bronquio principal derecho presenta ocupación casi completa de su lumen, con presencia de un nódulo sólido endobronquial además de compresión extrínseca, en contexto de una masa hiliar derecha y mediastínica de adenopatías confluentes, que se extiende comprometiendo compartimentos paratraqueal inferior y subcarinal, determina estenosis filiforme de las venas y la arteria pulmonar derechas, y de la vena cava superior. Oclusión completa del bronquio del lóbulo medio, atelectasia postobstructiva lobar. Pulmones regularmente insuflados, enfisema pulmonar severo. Masa espiculada de segmento basal medial del lóbulo inferior derecho de 31 mm, que contacta la pleura mediastínica a este nivel. Nódulo espiculado del lóbulo superior derecho de 14 mm, que contacta la pleura parietal, y otra de similares características segmento apicoposterior de lóbulo superior izquierdo de 15 mm. Derrame pleural derecho de leve cuantía, sin evidenciar nódulos pleurales. Aorta torácica con calcificación severa. Corazón de tamaño normal. No se demostró lesión ósea destructiva.
Impresión: Neoplasia broncogénica del lóbulo inferior derecho con implantes pulmonares en ambos lóbulos superiores, y extensa masa de adenopatías confluentes en el hilio derecho y mediastino con componente endobronquial, que determina obstrucción broncovascular para el pulmón derecho, y estenosis filiforme de la vena cava superior. Leve derrame pleural derecho. Ateromatosis de la aorta.